Hallazgos: Árbol traqueo-bronquial principal permeable. Secreciones traqueales y en el bronquio fuente derecho. Engrosamiento bronquial difuso. Retículo y vidrio esmerilado periférico en los lóbulos inferiores, que impresiona de leve mayor magnitud respecto a estudio previo. No se observan bronquiectasias por tracción ni panalización. Nódulo sólido bilobulado de 11 mm en segmento basal lateral del LII y nódulo de 4 mm en el segmento apicoposterior del LSI, sin cambios (imágenes 169 y 86 de la serie 1, respectivamente). Otros nodulillos en lóbulos superiores menores de 3 mm, sin cambios. Nódulos calcificados bilaterales, benignos. No han aparecido focos de condensación. Leve vidrio esmerilado y engrosamiento septal en lóbulos superiores, que no ha variado. Trazas de enfisema centrolobulillar y pequeños quistes aéreos pulmonares. No se observa derrame pleural ni neumotórax. Corazón de tamaño normal. Leve derrame pericárdico, sin cambios. Grandes vasos mediastínicos de calibre normal, el tronco pulmonar mide 28 mm. No se observan linfonodos mayores de 10 mm. Fracturas costales no desplazadas con signos de consolidación en evolución del 3º al 5º arco costales anteriores derechos. No se han agregado lesiones de aspecto agresivo en el esqueleto torácico. Aumento difuso de tamaño de la glándula tiroides, especialmente del lóbulo derecho. Discreta dilatación del esófago distal.
Impresión: Signos de enfermedad pulmonar intersticial, con patrón indeterminado para neumonía intersticial usual, de discreta mayor magnitud. Nódulos pulmonares izquierdos, estables. Leve derrame pericárdico. Bocio difuso. Resto del estudio sin cambios.